Informe de TC de tórax
Descripción de hallazgos: Examen técnicamente adecuado, con buena opacificación de la arteria pulmonar y sus ramas. No se observan defectos de llene categóricos en el árbol arterial pulmonar compatibles con trombos. Tronco de la arteria pulmonar de 19 mm de diámetro. Cámaras cardiacas de tamaño conservado, con relación VD/VI < 1. Pericardio sin alteraciones. Grandes vasos mediastínicos de calibre y trayecto normales. No se observan linfonodos mediastínicos aumentados de tamaño. Moderado derrame pleural derecho y leve izquierdo. Árbol traqueo-bronquial principal permeable, con algunas secreciones traqueales. Engrosamiento bronquial difuso y leve dilatación traqueal, sin cambios significativos. No se observan imágenes de condensación. Atelectasia parcial del lóbulo inferior derecho con impactación mucosa en algunos bronquios subsegmentarios basales. Atelectasia de morfología redondeada del lóbulo inferior izquierdo. Escaso enfisema paraseptal en los lóbulos superiores. Esqueleto torácico sin lesiones infiltrativas evidentes. Disminución de altura de los cuerpos vertebrales de T11, L1 y L2, con el aspecto de fracturas por aplastamiento. Catéter venoso subclavio derecho con extremo distal en vena cava superior.
Impresión: Examen sin evidencias de tromboembolismo pulmonar. Derrame pleural bilateral, mayor a derecha con atelectasias parciales de ambos lóbulos inferiores. Enfisema pulmonar. Disminución de altura de los cuerpos vertebrales de T11, L1 y L2, posiblemente secundario a fracturas por aplastamiento.